TC de tórax

Descripción de hallazgos:
Pequeño traqueocele. Árbol traqueo bronquial principal permeable. Engrosamiento bronquial de lóbulos inferiores y fenómenos de impactación mucosa de la vía aérea periférica. Múltiples y pequeñas imágenes de relleno alveolar que comprometen los lóbulos inferiores, lóbulo superior derecho y lóbulo medio y, en menor medida, el lóbulo superior izquierdo. No se observa derrame pleural ni neumotórax. Superficies pleurales y pericardio sin alteraciones. Corazón de tamaño normal. Tronco de la arteria pulmonar y aorta torácica de trayecto y calibre normales. Placas de ateromas calcificadas en arco aórtico y aorta descendente. No se observa linfonodos aumentados de tamaño. Esqueleto torácico sin lesiones traumáticas ni infiltrativas evidentes. Imágenes hipodensas en el parénquima hepático, sugerentes de quistes.

Impresión:
Opacidades de relleno alveolar bilaterale, de aspecto infeccioso - inflamatorio. Ateromatosis aórtica.